TOMOGRAFÍA COMPUTADA DE TÓRAX
HALLAZGOS: Tráquea y bronquios permeables, de calibre normal. La lesión de la región superior del hemitórax derecho ha disminuido de tamaño al comparar con estudio previo de Febrero, actualmente mide 7,7 x 5,3 cm en el plano axial. Esta lesión es espontáneamente hiperdensa y no presenta cambios significativos con el uso del contraste endovenoso. Había otra lesión nodular más pequeña que ya no se observa. No se observan nódulos pulmonares en el resto del parénquima. No se observa derrame pleural. Grandes vasos de trayecto y calibre conservado. Corazón de tamaño normal. En la estructura ósea destacan alteraciones concordantes con el antecedente de mieloma.